Tomografía computada de tórax

Descripción de hallazgos:
Árbol tráqueo-bronquial principal permeable. No se observa focos de condensación. Se observa en el parénquima nódulos pulmonares bilaterales, a mencionar: - Nódulo de 4 mm en el segmento posterior del lóbulo superior derecho (imagen 72), sin cambios. - Nódulo de 2 mm en el segmento posterior del lóbulo superior derecho (imagen 85), sin cambios. - Nódulo paracisural basal derecho, de 3 mm (imagen 143), sin cambios. - Nódulo subpleural de 3 mm (imagen 190) en lóbulo medio, sin cambios. - Nódulo en vidrio esmerilado, de 5 mm, basal izquierdo, en el segmento lingular superior (imagen 131), sin cambios. No se observa derrame pleural. Corazón de tamaño normal. Pericardio sin alteraciones. Grandes vasos mediastínicos de trayecto y calibre conservado. Ateromatosis aórtica coronaria. Reservorio de quimioterapia en región pectoral derecha cuyo extremo distal se encuentra en aurícula derecha. Se observa una trombosis parcial de la vena yugular derecha en el recorrido que describe el catéter. Adenopatías en cadena mamaria interna izquierda. No se observan lesiones óseas traumáticas ni destructivas del esqueleto torácico. Nódulo con densidad de partes blandas de 19 x 14 mm., en plano cutáneo de la región pectoral anterolateral izquierda a nivel de T11. Nódulo con calcificación periférica en partes blandas de la región pectoral derecha de 16 x 18 mm.

Impresión diagnóstica:
Control de colangiocarcinoma, con estabilidad de los nódulos pulmonares respecto a su tamaño. Adenopatias cervicales inferiores y de la cadena mamaria izquierda. Trombosis parcial de la vena yugular derecha. Ateromatosis aórtica y coronaria.